TC de tórax

Hallazgos:
Árbol traqueo-bronquial principal permeable. Retículo intralobulillar de predominio periférico en ambos campos pulmonares asociado a bronquiectasias y bronquioloectasias por tracción y opacidad en vidrio esmerilado de distribución parcheada. No se observa panal. No se observan imágenes de condensación. Pequeños nódulos de hasta 4 mm de distribución aleatoria en ambos campos pulmonares. Superficies pleurales y pericardio sin alteraciones. Corazón de tamaño normal. Calcificación de arterias coronarias. Grandes vasos mediastínicos de calibre y trayecto normales. Arco aórtico y aorta descendente con calcificaciones parietales. No se observa linfonodos mediastínicos aumentados de tamaño. Espondilosis dorsal. Leve acuñamiento de L1.

Impresión diagnóstica:
Signos de enfermedad pulmonar intersticial con fibrosis. Pequeños nodulillos pulmonares bilaterales de naturaleza indeterminada. Ateromatosis aortocoronaria.